DESCRIPCIÓN DE HALLAZGOS: Árbol tráqueo-bronquial principal permeable. Grandes vasos mediastínicos de calibre normal. Calcificaciones parietales del arco y segmento descendente de la aorta. Pulmones bien insuflados, sin imágenes de condensación. Escasas densidades reticulares intralobulillares en la corteza de los lóbulos inferiores, compatibles con fibrosis. También se observa un foco de fibrosis en el segmento basal medial del lóbulo inferior derecho. Nódulo calcificado de 7 mm en segmento lateral de lóbulo inferior derecho No se observa derrame pleural. Adenopatía hiliar derecha de 11 mm. Corazón de tamaño normal. Bocio difuso multinodular extendiendose hacia mediastino superior. Prótesis mamaria izquierda
IMPRESIÓN: Adenopatía derecha. Bocio multinodular intratorácico. Escasas imágenes de fibrosis cortical en los lóbulos inferiores.